TC DE TÓRAX
HALLAZGOS: Se logra adecuado contraste a nivel de arteria pulmonar y ramas segmentarias. Defectos de llene compatibles con trombo agudo, de ubicación central y con dilatación de ramas principales de ambas arterias pulmonares, con extensión a ramas segmentarias y subsegmentarias de lóbulos superiores, LM, língula y lóbulos inferiores. Tronco de la arteria pulmonar mide 29 mm. Cámaras cardiacas de tamaño normal, sin desviación septal y con relación VD/VI menor a 1. Calcificaciones en válvula mitral y arterias coronarias. Foco de condensación - atelectasia en los segmentos basales del LID, sugerente de infarto pulmonar. Atelectasia parcial de segmento lingular inferior y periférica en segmentos basales del LII. Árbol tráqueo-bronquial principal permeable. Grandes vasos mediastínicos de trayecto y calibre normal. Calcificaciones parietales de aorta torácica, abdominal y vasos supra-aórticos. No se observa nódulos sospechosos. No se observa derrame pleural ni linfonodos mediastínicos aumentados de tamaño. Esqueleto torácico sin lesiones de aspecto agresivo.
IMPRESIÓN: Extenso tromboembolismo pulmonar bilateral, de aspecto agudo, sin signos de sobrecarga ventricular derecha. Foco de condensación, que puede corresponder a infarto o hemorragia pulmonar. Atelectasias parciales en língula y basal izquierdo. Ateromatosis aorto-coronaria.